Descripción de hallazgos:
Tráquea y bronquios principales permeables. Vasos mediastínicos de calibre y trayecto conservados. Calcificaciones parietales marginales en aorta. No se observan condensaciones. Múltiples nódulos pulmonares sólidos bilaterales de distribución al azar y predominio en lóbulos inferiores, los de mayor tamaño corresponden a un nódulo de 9 mm en lóbulo inferior izquierdo (imagen 179) un nódulo de 14 mm en el lóbulo medio (imagen 183) y un nódulo de 9 mm en el lóbulo inferior izquierdo (imagen 225). Escasas opacidades reticulares basales bilaterales. No se observa derrame pleural. No se observa linfonodos mediastínicos aumentados de tamaño. Corazón de tamaño normal. No se observa derrame pericárdico. Esqueleto torácico sin lesiones traumáticas. Marcados cambios degenerativos en columna dorsal.

Impresión diagnóstica:
Múltiples nódulos pulmonares consistentes con implantes secundarios. Ateromatosis aortica.